TC de tórax

Hallazgos:
Artefacto de movimiento respiratorio, que disminuye la calidad de imagen. Adecuada opacificación de la arteria pulmonar y sus ramas, sin identificarse defectos de llenado. Tronco pulmonar de 23 mm de diámetro. Corazón de tamaño normal, con relación VD / VI conservada. Clips quirúrgicos post revascularización miocárdica. Calcificaciones coronarias. Pericardio fino. Finos electrodos epicárdicos. Aorta torácica de calibre normal. Ateromatosis cálcica de la aorta, con placas no calcificadas algo irregulares en aorta descendente. Tráquea y bronquios principales permeables. Marcado engrosamiento bronquial difuso, especialmente de los bronquios principales. Impactaciones mucosas en la vía aérea distal de los lóbulos inferiores. Leve enfisema pulmonar paraseptal y pequeños quistes pulmonares aislados del ápice derecho. No se observan focos de condensación ni nódulos pulmonares sospechosos. Atelectasias subsegmentarias de lóbulos inferiores y língula. Patrón de atenuación en mosaico pulmonar bilateral, con disminución de calibre de los vasos, especialmente en el pulmón izquierdo y lóbulo inferior derecho. Superficies pleurales sin alteraciones. No se observan linfonodos aumentados de tamaño. Esqueleto tóracico sin lesiones traumáticas ni destructivas. Alambres de esternotomía continuos. Nódulo sólido de 14 mm del cuadrante superointerno de la mama izquierda, con calcificaciones puntiformes periferia. Nódulo hipodenso de 12 mm de la pared torácica anterior izquierda del plano dermo-epidérmico. Áreas de hiporrealce mal definidas en los riñones, que se encuentran aumentados de tamaño.

Impresión diagnóstica:
Sin evidencia de tromboembolismo pulmonar. Enfisema pulmonar. Posible bronquiolitis constrictiva. Ateromatosis aortocoronaria. Nódulo mamario izquierdo. Nódulo dermo-epidérmico izquierdo torácico anterior, inespecífico. Signos de pielonefritis aguda bilateral.